Hallazgos:
El nacimiento de las arterias coronarias es normal. Circulación de dominancia derecha. El calcio coronario es de 1,2 unidades Agatston (UA). Corazón de tamaño normal. Raíz aórtica y arteria pulmonar de calibre conservado. No se observan nódulos pulmonares.